Hallazgos: Examen técnicamente adecuado, con buena opacificación de la arteria pulmonar y sus ramas. No se observan defectos de llene en el árbol arterial pulmonar compatibles con trombos. Tronco de la arteria pulmonar de 25 mm de diámetro. Cámaras cardiacas de tamaño conservado, con relación VD/VI < 1. Grandes vasos mediastínicos sin alteraciones. Como variante anatómica se identifica el origen común de la arteria carótida común izquierda y del tronco arterial braquiocefálico. Calcificaciones parietales aórticas. No se observan linfonodos mediastínicos aumentados de tamaño. Linfonodos calcificados en el hilio, ligamento pulmonar y paraesofágico inferior derechos. Superficies pleurales y pericardio sin alteraciones. Árbol traqueo-bronquial principal permeable. Leve engrosamiento parietal bronquial bilateral. Secreciones bronquiales. Pulmones adecuadamente insuflados, sin imágenes de condensación. Enfisema centrolobulillar bilateral de distribución difusa, de predominio en lóbulos superiores. Bullas apicales bilaterales de hasta 20 mm. Nódulo pulmonar calcificado de 5,8 mm en el segmento basal posterior del lóbulo inferior derecho, de aspecto benigno. Esqueleto torácico sin lesiones traumáticas ni infiltrativas evidentes.
Impresión diagnóstica: Examen sin evidencias de tromboembolismo pulmonar. Signos inflamatorios bronquiales. Enfisema pulmonar.